INFORME DE TC DE TÓRAX
DESCRIPCIÓN DE HALLAZGOS: Árbol traqueo-bronquial principal permeable. Opacidades en vidrio esmerilado difusas, periféricas y de predominio en las bases. Focos de condensación en ambos lóbulos inferiores Superficies pleurales y pericardio sin alteraciones. Corazón de tamaño normal. Grandes vasos mediastínicos de calibre y trayecto conservado. No se identifican adenopatías mediastínicas. Esqueleto torácico sin lesiones traumáticas ni destructivas.
IMPRESIÓN: Hallazgos altamente sugerentes de neumonía COVID 19.